TC DE TÓRAX

DESCRIPCIÓN DE HALLAZGOS:
Examen limitado por acentuado artefacto por movimiento respiratorio y adquisición en espiración. Vía aérea principal permeable. Pequeños focos de condensación y atelectasia periféricos en los segmentos basales posterior y lateral del lóbulo inferior derecho. No se observa nódulos pulmonares sospechosos. Pequeños nódulos sólidos de hasta 3 mm en el segmento posterior del lóbulo superior derecho, inespecíficos. No se observa derrame pleural. Dilatación del tronco pulmonar hasta 35 mm. Pequeños defectos de lleno hipodensos en ramas de la arteria pulmonar para los segmentos apical y anterior del lóbulo superior derecho, apicoposterior del lóbulo superior izquierdo y basal anteromedial del lóbulo inferior izquierdo con aspecto de trombos, en este estudio no angiográfico. Calcificaciones parietales aórticas y de los troncos supraaórticos, los que se encuentran elongados. Corazón aumentado de tamaño, principalmente por dilatación de la aurícula izquierda. Calcificación del anillo mitral y en el trayecto de las arterias coronarias. Linfonodos mediastínicos menores de 10 mm. Esqueleto torácico sin lesiones infiltrativas. Secuelas de fracturas costales bilaterales. Extenso hematoma del músculo recto abdominal izquierdo.

IMPRESIÓN:
Pequeños focos de condensación del lóbulo inferior derecho. Signos de tromboembolismo pulmonar segmentario bilateral. Dilatación del tronco de la arteria pulmonar sugerente hipertensión pulmonar. Cardiomegalia. Ateromatosis aortocoronaria. Hematoma intramuscular del recto abdominal izquierdo.